DESCRIPCIÓN DE HALLAZGOS:
Tráquea y bronquios permeables y de calibre conservado. Parénquima pulmonar de estructura normal. Granuloma calcificado en el lóbulo inferior derecho. Grandes vasos de configuración y calibre normal. Corazón de tamaño normal. Pericardio sin alteración. Linfonodos mediastínicos normales.

IMPRESIÓN DIAGNÓSTICA:
Examen sin hallazgos significativos.